Tomografía computada de tórax
Hallazgos: Vía aérea principal permeable. No se observan focos de condensación. Pequeño nódulo pulmonar de 3 mm en la periferia del segmento lateral del lóbulo medio. Atelectasias subsegmentarias bibasales. Derrame pleural laminar bilateral. Grandes vasos mediastínicos de calibre y trayecto conservados. Corazón de tamaño normal. Linfonodos mediastínicos de tamaño normal.
Impresión diagnóstica: Derrame pleural laminar bilateral.